Tomografía computada de tórax
Hallazgos: Marcado artefacto de movimiento respiratorio, que degrada la calidad del estudio. Vía aérea principal permeable. Traqueostomía con extremo distal del tubo a aproximadamente 42 mm de la carina. Foco de condensación en el lóbulo inferior derecho, que compromete principalmente el segmento basal lateral, asociado a algunas densidades nodulares centrolobulillares, algunas con distribución en árbol en brote. Leve engrosamiento septal del lóbulo inferior derecho. No se observa nódulos pulmonares sospechosos. Derrame pleural laminar derecho, de menor cuantía que en examen previo. No se observa neumotórax. Grandes vasos mediastínicos sin cambios, persistiendo el trombo de las venas innominada y cava superior. Cámaras cardíacas de tamaño conservado de tamaño conservado. Linfonodos mediastínicos de hasta 10 mm a nivel paratraqueal inferior derecho. Sonda enteral avanzada al abdomen. Catéter central derecho con extremo distal en vena cava superior. Esqueleto torácico sin lesiones destructivas.
Impresión: Foco de condensación y nódulos centrolobulillares en lóbulo inferior derecho, posiblemente de etiología inflamatoria - infecciosa. Derrame pleural laminar derecho. Resto del estudio sin cambios significativos.